TC de tórax

Descripción de hallazgos:
Vía aérea central permeable. Alteración difusa de arquitectura pulmonar caracterizada por bronquiectasias por tracción, quistes agrupados, opacidades reticulares y múltiples áreas de relleno alveolar que se distribuyen preferentemente la periferia y que de predominio basal, existe amplias zonas de aumento de la densidad del parénquima en vidrio esmerilado y focos de relleno alveolar especialmente ambos lóbulos superiores. Derrame pleural bilateral de moderada cuantía. Edema generalizado de tejido celular subcutáneo. Cardiomegalia global con acentuado crecimiento de cavidades derechas. Calcificación parcial de la válvula mitral. Calcificación leve de los vasos coronarios y moderada del arco aórtico. La imagen de abdomen superior muestra ascitis perihepática y periesplénica. Acuñamiento anterior de la 11ª vértebra dorsal con esclerosis. Marcapaso con caja en pared torácica superior izquierda y extremo de electrodo la región septal - Apical del VD.

Impresión:
Enfermedad pulmonar difusa fibrosante, extensas opacidades de relleno alveolar que sugieren sobreinfección. Derrame pleural bilateral, ascitis y edema generalizado. Cardiomegalia con dilatación de cavidades derechas. Ateromatosis aortocoronaria. Fractura flexo compresiva dorsal baja no reciente.